Tomografía computada de tórax
Hallazgos: Vía aérea central permeable. Pulmones insuflados, no se demostró nódulos sospechosos. Finas bandas de atelectasia en lóbulo medio y língula. No hay derrame pleural ni pericárdico. En el mediastino no se demostró adenopatías. No se demostró lesiones óseas destructivas.
Impresión: Sin evidencia de diseminación torácica.